TC DE TÓRAX

HALLAZGOS:
Vía venosa central ingresando por la vena subclavia derecha y con su extremo distal en aurícula izquierda. Traqueostomia bien situada con su extremo distal a 3 cm de la carina. Se mantienen los dos tubos de drenaje derechos, con sus extremos distales en similares ubicaciones. A izquierda se ha retirado el tubo pleural con persistiendo un drenaje con sus extremo distal en situación retroesofagica. Persiste atelectasia de ambos lóbulos inferiores, mayor a izquierda, Persiste e derrame pleural derecho, de similar magnitud que en examen previo, asociado a realce pleural y burbujas de gas A izquierda se observa disminución del derrame pleural loculado. También se observa disminución de la colección mediastínica hidroaérea periesofágica. Leve neumotórax izquierdo. Persiste trombo periférico en la vena yugular interna izquierda. Resto del examen sin cambios significativos

IMPRESIÓN:
Se he agregado leve neumotórax izquierdo. Colección hidroaérea mediastínica periesofágica de menor magnitud a estudio previo. Derrame pleural izuierdo de menor magnitud estudio previo. Resto sin cambios.